Tomografía computada de tórax

Hallazgos:
Vía aérea principal permeable. No se obesrva imágenes de condensación. No se observa derrame pleural ni neumotórax. Grandes vasos mediastínicos permeables y de calibre normal. Corazón de tamaño normal. Calcificaciones en arterias coronarias. Linfonodos mediastinicos e hiliares de tamaño normal. Pequeña imagen hipodensa en el lóbulo tiroideo izquierdo, de aproximadamente 3 mm. Reservorio de quimioterapia en pared torácica anterior izquierda con catéter con extremo en vena cava superior.

Impresión diagnóstica:
Examen sin evidencias de compromiso intratorácico secundario. Ateromatosis cálcica de arterias coronarias.